TC DE TÓRAX

HALLAZGOS:
Examen técnicamente limitado por artefacto de movimiento respiratorio e hipoinsuflación pulmonar. Vía aérea principal permeable, con secreciones en la tráquea distal y bronquio derecho. Pequeño traqueocele posterior derecho. Nódulo sólido de límites mal definidos y bordes irregulares, de 27 mm en el segmento apical del LSD, con broncograma aéreo y calcificaciones amorfas, que retrae el parénquima adyacente. Cambios de aspecto cicatricial en el vértice pulmonar izquierdo, con algunas calcificaciones. Extensas áreas de relleno alveolar bilaterales, de distribución difusa y de predominio central, con mayor compromiso de lóbulos superiores, que en su espesor presentan múltiples imágenes cistoideas que impresionan corresponder a enfisema centrolobulillar. No se observa elementos de fibrosis en las zonas de pulmón respetado. Atelectasia parcial del segmento basal posterior del LII. Derrame pleural bilateral de moderada cuantía, mayor a derecha. Superficie pleural y pericardio sin alteraciones. Origen común del tronco arterial braquicefálico y arteria carótida común izquierda (arco bovino). Placas calcificadas en aorta torácica y vasos supraaórticos. Corazón de tamaño aumentado. Calcificaciones en el plano valvular aórtico y arterias coronarias. Múltiples linfonodos mediastínicos de hasta 10 mm de diámetro menor. Esqueleto torácico sin lesiones destructivas. Calcificaciones pancreáticas. Lesiones focales en ambos riñones, con características de quistes simples. Diverticulosis cólica.

IMPRESIÓN:
Compromiso alveolar bilateral según lo descrito, que impresiona corresponder a neumonia multifocal y enfisema pulmonar. Nódulos pulmonar apical derecho que puede corresponder a cicatriz o a lesión neoplásica. Indispensable controlar. Derrame pleural bilateral. Cardiomegalia. Calcificaciones aortocoronarias y de vasos supraaórticos.